TC de tórax

Descripción de hallazgos:
Derrame pleural izquierdo, de leve cuantía, con un espesor de aproximadamente 2.7 cm. y presencia de realce de las hojas pleurales, en su espesor se encuentra un drenaje percutáneo tipo pig tail que ingresa por vía intercostal inferior izquierda. El derrame determina atelectasia subtotal del lóbulo inferior izquierdo donde se reconoce broncograma mucoso y condensación parenquimatosa parcial. El campo pulmonar derecho, expandido, con pequeñas opacidades peribronquiales en vidrio esmerilado. Mínimo enfisema pulmonar con algunas pequeñas bulas subpleurales a izquierda. Corazón y vasos del mediastino de calibre y trayecto normales, presencia de alguno ganglios inespecíficos paratraqueales inferiores y subcarinales.

Impresión:
Derrame pleural izquierdo, con realce de las hojas pleurales lo cual sugiere organización. Drenaje percutáneo normosituado. Pequeñas opacidades peribronquiales en el campo derecho de aspecto inflamatorio, condensación parcial del lóbulo inferior izquierdo. Leve aumento de tamaño de ganglios mediastínicos, inespecíficos.